Informe de TC de tórax

Descripción de hallazgos:
Tráquea y bronquios principales permeables, de calibre normal. No se observan focos de condensación pulmonar. Pequeño nódulo calcificado de 3 mm en el segmento apical del lóbulo superior derecho, y otro nódulo no calcificado de 2 mm en el segmento superior del lóbulo inferior izquierdo de aspecto indeterminado. Vasos mediastínicos permeables, de calibre normal. Corazón de tamaño normal. No se observan adenopatías mediastínicas ni timo. Leve ateromatosis cálcica aórtica.

Impresión:
Pequeños nódulos pulmonares, uno de aspecto benigno en el lóbulo superior derecho y otro de aspecto indeterminado en el lóbulo inferior izquierdo. Ateromatosis cálcica aórtica.